Hallazgos:
Se compara con examen previo del 22.11.2010. Árbol tráqueo-bronquial principal permeable. Grandes vasos mediastínicos de trayecto y calibre normal. Pequeños nódulos pulmonares (todos menores de 5 mm) no presentan variaciones. No se observa derrame pleural. No se observa linfonodos mediastínicos aumentados de tamaño. Corazón de tamaño normal. Cateter de quimioterapia con su extremo distal en vena cava superior.

Impresión diagnóstica:
Pequeños nódulos pulmonares menores de 1 cm de diámetro estables en tamaño.